Informe de TC de tórax
Descripción de hallazgos: Árbol tráqueo-bronquial principal permeable. Secreciones en el tercio inferior de la traquea. Grandes vasos mediastínicos de calibre normal, sin defectos de llene. Emergencia común de tronco braqueocefálico y carótida común izquierda. Algunas placas de ateroma calcificado en aorta descendente. Vías venosas en vena cava superior y tronco venoso braquiocefálico izquierdo. Derrame pleural izquierdo leve, no loculado. Derrame pleural marginal derecho. Atelectasias segmentarias de lóbulo inferior izquierdo y subsegmentarias del lóbulo inferior derecho. Sin otras imágenes de condensación ni nódulos. No se observa linfonodos mediastínicos aumentados de tamaño. Corazón de tamaño normal. Nódulo tiroideo.
Impresión diagnóstica: Derrame pleural izquierdo leve y marginal derecho. Atelectasias segmentarias izquierdas y subsegmentarias derechas.